TOMOGRAFÍA COMPUTADA DE TÓRAX
HALLAZGOS: Tráquea y bronquios principales permeables. Persiste diminuto nódulo de 3-4 mm subpleural de segmento basal posterior, sin variación. No se han agregado nuevos nódulos pulmonares. Elevación del hemidiafragma derechos, con leves fenómenos atelectásicos de la base pulmonar. No hay adenopatías mediastínicas. Aorta y arteria pulmonar de calibre normal. Corazón de tamaño normal. No hay derrame pleural ni pericárdico. Atelectasia basal izquierda. Bula subpleural segmento basal lateral del lóbulo inferior izquierdo, de 14 mm, sin variación.
IMPRESIÓN DIAGNÓSTICA: Diminuto nódulo pulmonar del lóbulo inferior izquierdo estable, puede corresponder a un linfonodo intrapulmonar. No hay evidencias de extensión intratorácica de su enfermedad neoplásica de base.